Tomografía computada de tórax
Hallazgos: Examen parcialmente adecuado, con regular opacificación de la arteria pulmonar y sus ramas. Artefacto de movimiento. Se observan defectos de llene en el árbol arterial pulmonar compatibles con trombos en rama segmentaria y subsegmentaria basal postero-medial derechas. No se observan otros defectos de llene categóricos. Tronco de la arteria pulmonar de 28 mm de diámetro. Cámaras cardiacas de tamaño conservado, con relación VD/VI cercana a 1. Grandes vasos mediastínicos sin alteraciones. Se observan adenopatías mediastínicas prevasculares, paratraqueales inferiores izquierdas y subcarinales. Adenopatías abdominales omentales y en hilio hepático. Superficie pericardio sin alteraciones. Moderado derrame pleural a izquierda de aspecto loculado y laminar a derecha. Árbol traqueo-bronquial principal permeable. Pulmones parcialmente insuflados, con imágenes de condensación en vidrio esmerilado en LSI y condensación de aspecto atelectásico basal izquierda. Esqueleto torácico sin lesiones destructivas.
Impresión: Tromboembolismo pulmonar segmentario y subsegmentario derecho, con probable sobrecarga ventricular derecha. Moderado derrame pleural izquierdo de aspecto loculado y laminar a derecha. Condensación en vidrio esmerilado en LSI y condensación de aspecto atelectásico basal izquierda. Adenopatías mediastínicas y abdominales.